TC de tórax
Hallazgos: Se obtiene contraste adecuado de la arteria pulmonar y sus ramas. El tronco de la arteria pulmonar se observa dilatado (3.6 cm). No se observa defectos de llene sugerentes de trombos hasta ramas segmentarias. Aumento de volumen de las cámaras cardíacas derechas. Enfisema pulmonar avanzado. No se observa focos de condensación. No se observa neumotórax.